DESCRIPCIÓN DE HALLAZGOS:
Persisten sin cambios significativos las atelectasias subsegmentarias basales derechas y segmentarias de los segmentos basal posterior y basal lateral del lóbulo inferior izquierdo. Leve derrame pleural izquierdo, asociado a fenómenos atelectásicos pasivos, sin cambios. No se observa nódulos pulmonares mayores a 4 mm. Corazón de tamaño normal. Pericardio sin alteraciones. Grandes vasos mediastínicos de trayecto y calibre normales. Ateromatosis aorto-coronaria y de vasos supraaórticos. Calcificaciones del plano valvular aórtico. Linfonodo hiliar derecho de 10 mm en su eje menor, sin cambios. No se observa otros linfonodos aumentados de tamaño. Catéter venoso central derecho, con su extremo en vena cava superior. Esqueleto torácico sin lesiones traumáticas ni destructivas evidentes.

IMPRESIÓN:
Leve derrame pleural izquierdo, asociado a atelectasias basales, sin cambios significativos. Resto del estudio sin cambios.